TC de tórax
Descripción de hallazgos: La masa mediastínica anterior con calcificaciones amorfas centrales y realce heterogéneo tras la administración del contraste, ha disminuido levemente de tamaño principalmente en su eje anteroposterior, actualmente mide 90 x 62,5 x 90 mm aproximadamente en sus ejes transverso, anteroposterior y cefalocaudal (previamente 90 x 66 x 100 mm). Esta masa contacta en su aspecto medial la aurícula derecha, la aorta ascendente, vena cava superior y vena pulmonar anterior derecha, sin infiltrarlas; hacia anterior contacta la superficie pleural en su porción más craneal y hacia su aspecto lateral el parénquima pulmonar. . Múltiples masas y nódulos pulmonares algunos de los cuales han disminuido levemente de tamaño, a modo de ejemplo la masa del LSD que infiltra el bronquio fuente derecho mide 42 mm (46 mm en el previo), hay resolución de la atelectasia del lóbulo medio visualizada en estudio previo. No se observa nuevos nódulos. Superficies pleurales y pericardio sin alteraciones. Corazón de tamaño normal. Grandes vasos mediastínicos de trayecto y calibre normales. No se observan linfonodos mediastínicos aumentados de tamaño. Nódulos tiroideos bilaterales de hasta 14 mm, sin cambios. Dos nódulos mamarios izquierdos parcialmente calcificados de hasta 19 mm, sin cambios.
Impresión: Leve disminución de tamaño de lesión primaria mediastínica. Leve disminución de tamaño de algunas de los implantes pulmonares, no se observan nuevas lesiones. Nódulos tiroideos bilaterales sin cambios. Nódulo mamario izquierdo parcialmente calcificado sin cambios.